DESCRIPCIÓN DE HALLAZGOS:
Vía aérea principal permeable. Bandas atelectásicas basales. No se observa focos de condensación ni nódulos pulmonares sospechosos. Pequeños nódulos calcificados benignos en los lóbulos superiores. Grandes vasos mediastínicos permeables y de calibre conservado. No se observa derrame pleural. Corazón de tamaño normal. Calcificaciones coronarias y en la raíz aórtica, no se observa derrame pericárdico. Linfonodos mediastínicos normales. Mínima dilatación de la vía biliar intrahepática, la extrahepática de calibre normal. Calcificaciones esplénicas. Pequeñas imágenes focales hipodensas bilaterales en el parénquima hepático de hasta 11 mm, de naturaleza indeterminada. No se observa lesiones óseas infiltrativas.